Informe de TC de tórax

Hallazgos:
Secuela de traqueostomía. Deformidad sacular posterolateral de menor tamaño, actualmente de 5 mm de profundidad. Persiste el contenido endoluminal hipondenso en el bronquio para el lóbulo inferior izquierdo, que determina la atelectasia lobar completa, sin variaciones. Atelectasia de los segmentos basales del lóbulo inferior derecho, sin cambios. Ha aparecido una tenue opacidad en vidrio esmerilado redondeada en el segmento posterior del lóbulo superior derecho (imagen 132), inespecífica. No han aparecido focos de condensación ni nódulos pulmonares. Derrame pleural izquierdo, con pequeño lóculo lateral, de leve menor cuantía y con características similares. No ha aparecido neumotórax ni neumomediastino. Disminución de los cambios inflamatorios de las partes blandas de la pared abdominal en el flanco izquierdo. Se ha retirado el catéter central derecho se instalado catéter central periférico izquierdo con extremo distal en vena cava superior. El resto el estudio no ofrece nuevos hallazgos relevantes que consignar.